INFORME DE TC DE TÓRAX

ANTECEDENTES CLÍNICOS:
Anemia aguda, daño hepático crónico, encefalopatía hepática, sin hemorragia digestiva evidente. Se compara con tomografía de tórax del día previo.

HALLAZGOS:
Examen limitado por artefacto de movimiento respiratorio y cardíaco. Aorta torácica permeable de calibre normal en todos sus segmentos. No se observa flap de disección, hematoma intramural ni alteraciones perivasculares. Escasas calcificaciones parietales aórticas y en el origen de los troncos supraaórticos, estos últimos se encuentran permeables. No hay evidencia de sangrado activo en el tórax. Tronco arterial pulmonar de calibre normal, con permeabilidad de sus ramas principales. Sonda enteral avanzada a estómago. Resto sin cambios significativos.